INFORME DE TC DE TÓRAX
ANTECEDENTES CLÍNICOS: Dolor abdominal estudio.
HALLAZGOS: Vía aérea principal permeable. No se observan focos de condensación. No se observan nódulos mayores a 5 mm de aspecto sospechoso. Dos opacidades nodulares de morfología poligonal de 4 mm en lóbulo medio (imágenes 113 y 104, serie 3), con el aspecto de linfonodos intra-pulmonares. Opacidad nodular subpleural basal posterior derecha, parcialmente calcificada, posiblemente benigna. Pleura sin alteraciones. Pericardio fino, sin derrame. Corazón de tamaño conservado. Calcificaciones en vasos coronarios. Grandes vasos mediastínicos elongados y permeables. Tronco de la arteria pulmonar dilatada, mide 33 mm. Placas ateromatosas mixtas en aorta y troncos supraaórticos. No se observan linfonodos mediastínicos aumentados de tamaño. Esqueleto torácico sin lesiones agresivas evidentes. Cambios degenerativos en columna dorsal y calcificaciones en partes blandas de ambas articulaciones acromioclaviculares.
IMPRESIÓN: Ateromatosis aórtica-coronaria. Dilatación del tronco de la arteria pulmonar.